Descripción de hallazgos: Tráquea y bronquios principales permeables. Abundantes bronquiectasias quísticas, muchas de ellas con niveles hidroaéreos, de distribución preferente en ambos lóbulos inferiores y en lóbulo medio, se asocia a atelectasia cicatricial con reemplazo fibroso completo del lóbulo inferior izquierdo, y extensas áreas de atrapamiento aéreo, además de opacidades centrolobulillares ramificadas en “ árbol en brote”. No observo opacidad reticular ni panalización. Al comparar con estudio previo disponible dicho compromiso difuso de la vía aérea y del parénquima pulmonar no ha variado significativamente. Aorta torácica elongada y tortuosa, con dilatación del segmento ascendente que llega a 4 cm. Arteria pulmonar de calibre normal. Corazón aumentado de tamaño. No observo derrame pleural ni pericárdico. Ganglios de ubicación paratraqueal y subcarinal que no superan los 10 mm. No observo lesiones óseas sospechosas.
Impresión diagnóstica: Extensa alteración de la vía aérea difusa, caracterizada por bronquiectasias, atrapamiento aéreo y fenómenos exudativos de la vía aérea pequeña, que no han variado significativamente al comparar con estudio previo, y se acompañan de atelectasia cicatricial completa del lóbulo inferior izquierdo y parcial del lóbulo inferior derecho. Dilatación de la aorta ascendente. Cardiomegalia.